Informe de TC de tórax

Descripción de hallazgos:
Pequeños nódulos pulmonares sin cambios al comparar con estudio previo. No han aparecido otros nódulos pulmonares. No se observan focos de condensación. Superficies pleurales normales. Grandes vasos de trayecto y calibre normal. No se observan adenopatías mediastínicas.

Impresión:
Pequeños nódulos pulmonares estables.